TOMOGRAFÍA COMPUTADA DE TÓRAX

HALLAZGOS:
Árbol traqueo bronquial principal permeable. Engrosamiento de pared de bronquios segmentarios y subsegmentarios, con algunas imágenes de impactación mucosa. Algunos nodulillos centrolobulillares de predominio en lóbulos superiores. Algunas bandas parenquimatosas retractiles de aspecto residual en segmento apical derecho y en lóbulo inferior izquierdo. Discreta disminución de volumen del lóbulo superior derecho. Superficies pleurales y pericardio sin lesiones. Corazón de tamaño normal. Grandes vasos mediastínicos son de trayecto y calibre normal. El tronco de la arteria pulmonar mide 24 mm. Placas hipodensas en aorta descendente. Linfonodos mediastínicos de tamaño normal. Linfonodo paratraqueal derecho calcificado.

IMPRESIÓN DIAGNÓSTICA:
Ateromatosis aórtica. Bandas parenquimatosas retractiles de aspecto residual. Discretos signos de enfermedad de la vía aérea, con engrosamiento parietal e impactación mucosa bronquial.